TC de tórax
Descripción de hallazgos: Vía aérea principal permeable. No se observa focos de condensación. Compromiso pulmonar difuso caracterizado por opacidades en vidrio esmerilado parcheadas peribroncovasculares (especialmente en lóbulo medio y língula) y periféricas (en los lóbulos inferiores), de predominio a izquierda, con leve predominio basal y compromiso de las regiones anteriores de los lóbulos superiores, especialmente a izquierda, asociado abronquiectasias y bronquiolectasias por tracción, con un incipiente foco panalización en segmentos basales del lóbulo inferior izquierdo. Muy tenues densidades centrolobulillares en vidrio esmerilado los lóbulos superiores. No se observa nódulos de morfología sospechosa. Quiste aéreo pared fina en el lóbulo inferior izquierdo 14 mm y otros más pequeños en el lóbulo superior derecho No se observa derrame pleural. Grandes vasos mediastínicos de calibre normal, particular, la arteria pulmonar mide 28 mm. Corazón de tamaño normal, calcificaciones en la raíz aórtica. No se observa derrame pericárdico. Tampoco se identifican adenopatías. Sin lesiones óseas de carácter agresivo. Pequeño nódulo suprarrenal izquierdo de 11 mm con densidad de -3 UH, compatible con adenoma.
Impresión diagnóstica: Enfermedad pulmonar difusa con predominio en vidrio esmerilado y algunos elementos de fibrosis, inconsistente con UIP, que puede corresponder a neumonitis por hipersensibilidad o estar en contexto enfermedad colágeno - vascular.